Descripción de hallazgos: Árbol tráqueo-bronquial principal permeable. Calcificaciones parietales de la traquea, bronquios principales y segmentarios. Tronco de la arteria pulmonar de 31 mm, Grandes vasos mediastínicos de trayecto normal. Ateromatosis cálcica aorta torácica y coronaria. Pulmones hipoinsuflados. Opacidades en vidrio esmerilado bilaterales que pueden estar en contexto de hipoinsuflación.. Enfisema paraseptal y centrolobulillar con una bula de 2 cm. en el lóbulo medio. Severo derrame pleural bilateral asociado a focos de condensación atelectásicos en ambos lóbulos inferiores y lóbulo medio, sin cambios al comparar con examen previo. Leve cantidad de gas periesofágico a nivel del tercio distal del esófago. No se observa linfonodos mediastínicos aumentados de tamaño. Corazón aumentado de tamaño.
Impresión: Derrame pleural bilateral severo, asociado a focos de condensación atelectásicos en ambos lóbulos inferiores y lóbulo medio. Leve enfisema paraseptal y centrolobulillar. Cardiomegalia. Aumento de calibre de la arteria pulmonar. Ateromatosis cálcica aorta torácica.